HALLAZGOS: Árbol traqueo-bronquial principal permeable. No observo focos de condensación. Ha aparecido un mínimo cantidad de líquido pericárdico. Líquido pleural laminar derecho. Grandes vasos mediastínicos de trayecto y calibre normal. El tronco arteria pulmonar mide 28 mm. Ateromatosis aórtica y de vasos supraaórticos. Corazón de tamaño normal. Adenopatías supraclaviculares izquierdas de hasta 27 mm en el eje mayor, en cadena mamaria interna derecha y paracardíacas derechas de hasta 10 mm. Las izquierdas determinan compresión de la vena yugular interna. No se observan lesiones óseas de aspecto agresivo. Pequeña imagen dermo-epidérmico hipodensa de 9 mm, inespecífica en la región preesternal inferior.
IMPRESIÓN: Adenopatías supraclaviculares izquierdas, en cadena mamaria interna y paracardíacas a derecha.. Mínima cantidad de líquido pericárdico y pleural derecho. Ateromatosis aórtica y vasos supraaórticos.